Tomografía computada de tórax

Hallazgos:
Vía aérea principal permeable. Persistencia del retículo periférico subpleural bilateral de predominio superior. Se asocia la presencia de algunas bronquiolectasias por tracción que son algo mayores hacia las bases. Si bien ha disminuido el compromiso por vidrio esmerilado, han aumentado discretamente en densidad y número las opacidades pseudonodulares y focos de condensación y relleno subpleurales. No se observa panalización. No se identifica derrame pleural ni pericárdico. Corazón de tamaño normal. Grandes vasos mediastínicos de trayecto y calibre normal. Placas de ateroma mixtas en aorta descendente. Origen común del tronco braquiocefálico y arteria carótida común izquierda, como variante anatómica. No se observan linfonodos mediastínicos aumentados de tamaño. El linfonodo prominente paratraqueal inferior derecho no muestra variaciones de tamaño y es menor de 10 mm. Esqueleto torácico sin lesiones traumáticas ni destructivas. Cambios degenerativos de la columna dorsal. Fractura antigua del aspecto del cuerpo esternal. Reservorio de quimioterapia en plano subcutáneo de la región pectoral derecha con extremo distal del catéter en vena cava superior.

Impresión:
Discreta progresión de las alteraciones pulmonares difusas que sugieren NSIP/ COP. Resto del estudio sin nuevos hallazgos que consignar.